HALLAZGOS: Árbol traqueo-bronquial principal permeable. Aumento de tamaño de la masa de partes blandas que rodea los bronquios para los segmentos superior y basal posterior del lóbulo inferior derecho, actualmente la del segmento basal posterior tiene un diámetro de 23 mm (previo 13 mm). Aumento del número y tamaño de todos los nódulos pulmonares bilaterales, a modo ejemplo, un nódulo del segmento basal posterior del lóbulo inferior izquierdo que medía 5 mm, mide 10 mm y un nódulo de la língula creció de 6 a 9 mm. No se observa imágenes de condensación. No se identifica derrame pleural. Corazón de tamaño normal. Pericardio sin alteraciones. Grandes vasos mediastínicos de trayecto y calibre normales. Ateromatosis aortica y coronaria. Linfonodos mediastínicos e hiliares derechos, menores de 10 mm. Leve aumento de tamaño de algunos linfonodos paracardíacos derechos. Esqueleto torácico sin lesiones traumáticas ni infiltrativas evidentes. Catéter venoso central derecho con extremo distal en vena cava superior, sin cambios de posición.
IMPRESIÓN: Significativo aumento de tamaño de los nódulos y masas pulmonares bilaterales. Ateromatosis aortocoronaria.